Informe de TC de tórax
Hallazgos: Tráquea y bronquios fuentes permeables. Opacidades de relleno alveolar en la periferia del lóbulo inferior derecho. Extenso derrame pleural izquierdo asociado a atelectasia de parte del lóbulo superior y la totalidad del lóbulo inferior. No se observa neumotórax. Aorta torácica elongada y dilatada, con extensas placas de ateroma parcialmente calcificadas parietales y en troncos supraaórticos, varias de superficie irregular y un aneurisma parcialmente trombosado en aorta descendente torácica distal, sin variaciones significativas respecto a AngioTC reciente. Tronco de la arteria pulmonar de calibre normal. Corazón aumentado de tamaño, con extensas calcificaciones en arterias coronarias y en el plano valvular aórtico. No se observa derrame pericárdico. Leve dilatación y contenido líquido y gas en esófago proximal y medio. Respecto a estudio previo se observa aumento de tamaño de los linfonodos axilares, asociado a mayor densidad del tejido adiposo circundante.
Impresión diagnóstica: Extenso derrame pleural izquierdo asociado a atelectasia del lóbulo inferior y parte del lóbulo superior. Opacidades de relleno alveolar pulmonares basales derechas de aspecto atelectásico. Dilatación aórtica y aneurisma de aorta descendente parcialmente trombosado, sin cambios respecto a examen previo. Ateromatosis cálcica aórtica, de troncos supraaórticos y arterias coronarias, con placas de aspecto vulnerable en arco y aorta descendente.